TC de tórax

Hallazgos:
Vía aérea principal permeable, con algunas secreciones en el lumen de la tráquea. No se observa focos de condensación ni nódulos de morfología sospechosa. Tenues densidades micronodulares centrolobulillares en vidrio esmerilado en los lóbulos superiores. Enfisema paraseptal sustancial. No se observa derrame pleural. En el tejido adiposo extrapleural adyacente al octavo arco costal posterior derecho se observa un nódulo sólido bien delimitado, de densidad homogénea, que se extiende al plano muscular adyacente, mide aproximadamente 32 x 18 mm. Otra lesión sólida de similares características de 20 x 28 mm en el tejido adiposo extrapleural adyacente al 12º arco costal derecho, contacta los elementos posteriores del cuerpo vertebral de T12 y otra lesión similar más pequeña de 8,5 mm adyacente quinto arco costal posterior derecho. Grandes vasos mediastínicos permeables y de calibre normal. Placas de ateroma hipodensas en el origen de los troncos supraaórticos, determinando estenosis de aproximadamente 50% en la arteria subclavia izquierda. No se observa adenopatías mediastínicas en según criterio de tamaño. No se observa lesiones óseas destructivas.

Impresión diagnóstica:
Nódulos sólidos extrapleurales derechos, según lo descrito, que pudieran corresponder a plasmocitomas. Enfisema pulmonar y signos de bronquiolitis respiratoria, en relación con hábito tabáquico. Ateromatosis del origen de la arteria subclavia izquierda.